Tomografía computada de tórax
Hallazgos: Árbol traqueo-bronquial principal permeable. Nódulos pulmonares sólidos bilaterales de distribución aleatoria, los de mayor tamaño: de 15 mm en el segmento superior del lóbulo inferior derecho (imagen 190), de 18 y 11 mm en el lóbulo medio (imágenes 289 y 267 respectivamente) y de 11 mm en la língula (imagen 254). Leve enfisema pulmonar centrolobulillar y paraseptal sustancial. No se identifica focos de condensación. Áreas de panalización periférica bibasal, asociada tenue vidrio esmerilado y algunas bronquiolectasias por tracción. No se observa derrame pleural. Corazón con leve dilatación del VI. Pericardio sin alteraciones. Grandes vasos mediastínicos de trayecto y calibre normales. Moderada ateromatosis aórtica y de vasos supraaórticos con placas de superficie ulcerada en el arco. Leve dilatación de la raíz aórtica. Adenopatías subcarinal de 12 mm, subaórtica de 11 mm, retrocrurales derechas de hasta 21 mm e hiliar izquierda de 11 mm Esqueleto torácico sin evidencias de lesiones traumáticas ni destructivas. Moderados cambios degenerativos vertebrales multisegmentarios. Pequeños nódulos hipodensos tiroideos.
Impresión: Nódulos pulmonares sólidos bilaterales, de probable origen secundario. Adenopatías mediastínicas e hiliares izquierdas. Enfisema y signos de fibrosis pulmonar. Ateromatosis aórtica, con placas de aspecto vulnerable en el arco. Leve dilatación de la raíz aórtica. Leve dilatación ventricular izquierda.